Hallazgos: Árbol traqueo-bronquial principal permeable. Pulmones adecuadamente insuflados, sin imágenes de condensación ni nódulos sospechosos. Finas bandas atelectásicas en el parénquima adyacente a la gran hernia hiatal conocida. Superficies pleurales y pericardio sin alteraciones. Corazón de tamaño normal, con calcificaciones coronarias. Grandes vasos mediastínicos de trayecto y calibre normales. Ateromatosis del arco aórtico. Adenopatía paratraqueal inferior derecha de 12 mm. Espondilosis dorsal. Cambios degenerativos de ambas cabezas humerales. No se observan lesiones óseas de aspecto agresivo.
Impresión: Hernia hiatal con ascenso del estómago. Ateromatosis aórtica. Adenopatía paratraqueal inferior derecha.